TC de tórax

Hallazgos:
Árbol traqueo-bronquial principal permeable. No se identifican imágenes de condensación ni nódulos mayores de 5 mm. Superficies pleurales y pericardio sin alteraciones. Corazón de tamaño normal. Grandes vasos mediastínicos de trayecto y calibre normales. Pequeñas adenopatías pretraqueales e hiliar derecha, de hasta 10 mm en su eje menor, inespecífica. Esqueleto torácico sin lesiones óseas de aspecto agresivo.

Impresión diagnóstica:
Adenopatías mediastínicas e hiliar derecha, inespecíficas.